TC de tórax

Descripción de hallazgos:
Examen técnicamente adecuado, con buena opacificación de la arteria pulmonar y sus ramas. No se observan defectos de llene en el árbol arterial pulmonar compatibles con trombos. Tronco de la arteria pulmonar de 37 mm de diámetro. Cámaras cardiacas aumentadas de tamaño en forma global, con relación VD/VI < 1. Electrodo de DAI en el VD Grandes vasos mediastínicos sin alteraciones. No se observan linfonodos mediastínicos aumentados de tamaño. Superficies pleurales y pericardio sin alteraciones. Árbol traqueo-bronquial principal permeable. Moderado enfisema centrolobulillar y paraseptal. Foco de condensación en la periferia del segmento medial del lóbulo medio. Algunas opacidades en vidrio esmerilado en segmento apical del LSD No se observa derrame pleural.

Impresión:
Examen sin signos de tromboembolismo pulmonar. Moderado enfisema pulmonar. Foco de condensación en LM y opacidades en vidrio esmerilado del LSD de aspecto inflamatorio-infeccioso. Cardiomegalia.